HALLAZGOS:
Árbol tráqueo-bronquial principal permeable. Grandes vasos mediastínicos de trayecto y calibre normal. Sonda enteral en el lumen esofágico. Opacidades pulmonares en vidrio esmerilado y centrolubulillares en los segmentos posteriores de ambos pulmones. Se observa derrame pleural izquierdo asociado a atelectasia basal izquierda. No se observa linfonodos mediastínicos aumentados de tamaño. Corazón de tamaño normal. Esófago distendido con líquido en su interior Lesión lítica, expansiva en la mitad izquierda del manubrio esternal, extendiéndose a la primera articulación esternocondral que destruye la cortical y que se asocia a masa de partes blandas hacia la pared torácica anterior.

IMPRESIÓN:
· Compatible con bronquiolitis por aspiración. · Derrame pleural izquierdo. · Condensación izquierda asociada al derrame. · Lesión lítica del manubrio esternal de aspecto agresivo que, por los antecedentes clínicos, podría corresponder como primera posibilidad a un implante secundario.